Informe de TC de tórax
Hallazgos: Árbol traqueobronquial principal permeable. Parénquima pulmonar sin imágenes de condensación ni nódulos sospechosos. Atelectasia del segmento basal posterior derecho y subsegmentaria a la porción declive izquierda. Superficies pleurales y pericardio sin alteraciones. Corazón de tamaño normal. Grandes vasos mediastínicos de trayecto y calibre normales. No se observan linfonodos mediastínicos aumentados de tamaño. No se identifican lesiones óseas traumáticas ni destructivas. Gran hematoma parenquimatoso hepático de 94 mm de diámetro mayor, que compromete debe los segmentos V, VII y VIII.
Impresión diagnóstica: Hematoma hepático. Atelectasia del segmento basal posterior derecha y subsegmentaria izquierda.